Hallazgos: Examen técnicamente adecuado, con buena opacificación de la arteria pulmonar y sus ramas. No se observan defectos de llene en el árbol arterial pulmonar compatibles con trombos. Tronco de la arteria pulmonar de 31 mm, sin cambios. Cámaras cardiacas de tamaño conservado, con relación VD/VI < 1. Calcificaciones coronarias. Restantes grandes vasos mediastínicos sin alteraciones. Ateromatosis del arco aórtico. Adenopatía subcarinal de 12 mm de aspecto reactivo. Superficies pleurales y pericardio sin alteraciones. Árbol traqueo-bronquial principal permeable. Compromiso parenquimatoso pulmonar mantiene similar extensión pero con condensación actual de los extensos focos en vidrio esmerilado visualizados en estudio previo. Persiste en engrosamiento septal liso. Leve enfisema paraseptal. Esqueleto torácico sin lesiones agresivas. Contenido denso en bacinete vesicular.
Impresión diagnóstica: Examen sin evidencias de tromboembolismo pulmonar. Progresión morfológica de los focos neumónicos siendo actualmente francas condensaciones, pero que han mantenido su extensión. Leve enfisema pulmonar. Contenido denso en vesícula biliar, pudiera corresponder a barro o litisis. Se sugiere estudiar con ecotomografía diferida. Resto sin cambios significativos.